Tomografía computada de tórax
Hallazgos: Árbol tráqueo-bronquial principal permeable, con algunas secreciones adheridas a la pared anterior del bronquio principal derecho. No se observa imágenes de condensación. Nódulos pulmonares derechos de hasta 4 mm, ubicados en el segmento anterior del lóbulo superior derecho (imagen 120 serie 1), segmento superior del lóbulo inferior derecho (imagen 171 serie 1) y segmento basal posterior del lóbulo inferior derecho (imagen 238 serie uno). También se identifica un nódulo poligonal adyacente a la cisura izquierda, en el segmento ápico-posterior, de 5 mm, posiblemente linfonodo intrapulmonar. Mínimo enfisema paraseptal en el ápice derecho. Tenues densidades micronodulares en los lóbulos superiores, de predominio periférico, compatibles con bronquiolitis respiratoria en relación con hábito tabáquico. Superficies pleurales y pericardio sin alteraciones. No se observa derrame. Corazón de tamaño normal. Grandes vasos mediastínicos de trayecto y calibre conservados. No se observa linfonodos mediastínicos aumentados de tamaño. No se observa lesiones óseas destructivas.
Impresión: Mínimo enfisema pulmonar derecho. Pequeños nódulos pulmonares derechos, de naturaleza indeterminada.